Hallazgos:
Vía aérea central permeable. Engrosamiento bronquial bilateral. No se observan imágenes de condensación. Leves cambios cicatriciales en el LSD. Nódulos pulmonares subpleurales bilaterales, el mayor paracisural derecho de 7 mm, de aspecto benigno. Nódulo de 4 mm en el segmento posterior del LSD No se observa derrame pleural ni neumotórax. Grandes vasos mediastínicos de trayecto y calibre normales, con algunas placas de ateroma parietales aórticas y en arteria subclavia izquierda. Corazón de tamaño conservado, con extensas calcificaciones en arterias coronarias. Linfonodos paracardìaco derecho de 7 mm. No se observan linfonodos mediastínicos mayores de 10 mm.

Impresión:
Pequeño nódulo pulmonar derecho de naturaleza indeterminada. Ateromatosis cálcica aórtica y de arterias coronarias.